Informe de TC de tórax

Hallazgos:
Arteria pulmonar adecuadamente contrastada, aumentada de calibre mide 33 mm a nivel del tronco. No se observan defectos de llene sugerentes de tromboembolismo pulmonar. Aorta permeable de calibre normal. Corazón de tamaño dentro de límites normales. Se dispone para comparar de examen del 14/06/2010, respecto del cual nuevamente se observan cambios de lobectomía inferior izquierda, sin signos de recidiva local de primario operado. En el presente examen no se observan imágenes nodulares ni masas en el parénquima pulmonar. Se ha hecho evidente importantes opacidades en vidrio esmerilado difusas, las que se asocian a imágenes reticulares intra e interlobulillar y bronquiectasias por tracción de predominio periférico y basal, principalmente a derecha. Aumento en el número de linfonodos mediastínicos, prevasculares, paratraqueales, subcarinales e hiliares derechos, que miden hasta 13 mm. Árbol tráqueo-bronquial principal permeable. No se observa derrame pleural.

Impresión diagnóstica:
Examen sin signos de tromboembolismo pulmonar. Signos de hipertensión pulmonar. Enfermedad pulmonar intersticial difusa con elementos de fibrosis. Las imágenes en vidrio esmerilado que se ha hecho evidentes en el presente examen, a pesar de inespecíficas, pueden estar en el contexo de un proceso inflamatorio-infeccioso sobre agregado. Se sugiere control evolutivo. Adenopatías mediastínicas e hiliares derechas.